Informe de TC de tórax
Hallazgos: Vía aérea central permeable. Estructuras vasculares mediastínicas de trayecto y calibre normales. Escasas placas calcificadas en las paredes aórticas. No se observa linfonodos mediastínicos aumentados de tamaño. Corazón de tamaño normal. Calcificaciones en arterias coronarias. Pericardio fino. Numerosos nódulos pulmonares bilaterales de distintos tamaños, de distribución al azar y predominante en los lóbulos inferiores. El de mayor tamaño mide aproximadamente 23 mm de diámetro en el segmento superior del lóbulo inferior derecho (imagen 79). No se observan lesiones en el esqueleto torácico.
Impresión: Nódulos pulmonares bilaterales compatibles con metástasis. Ateromatosis aórtica y coronaria.